TOMOGRAFÍA COMPUTADA DE TÓRAX

DESCRIPCIÓN DE HALLAZGOS:
Examen técnicamente adecuado, con buena opacificación de la arteria pulmonar y sus ramas. No se observan defectos de llene en el árbol arterial pulmonar compatibles con trombos. Tronco de la arteria pulmonar de 41 mm de diámetro. Cámaras cardiacas levemente aumentada de tamaño, con relación VD/VI < 1. Resto de los Grandes vasos mediastínicos sin alteraciones. No se observan linfonodos mediastínicos aumentados de tamaño. Superficies pleurales y pericardio sin alteraciones. Árbol traqueo-bronquial principal permeable. Pulmones adecuadamente insuflados, persiste nódulo pulmonar en vidrio esmerilado de la lingula de 3.5 mm, sin cambios (imagen 143). No se identifican condensación ni otros nódulos pulmonares mayores de 5 mm de diámetro. Esqueleto torácico sin lesiones traumáticas ni infiltrativas evidentes. Alambres de esternotomía continuos.

IMPRESIÓN DIAGNÓSTICA:
Examen sin evidencias de tromboembolismo pulmonar. Dilatación del tronco la arteria pulmonar similar a estudio previo. Leve cardiomegalia. Estabilidad del nódulo en vidrio esmerilado de la língula, sin cambios.